INFORME DE TC DE TÓRAX

DESCRIPCIÓN DE HALLAZGOS:
Vía aérea principal permeable. Traqueocele posterolateral derecho. Ascenso del hemidiafragma izquierdo. No se observa imágenes de condensación. Bandas parenquimatosas densas en los lóbulos inferiores, de aspecto residual. Opacidades en vidrio esmerilado basales izquierdas, posiblemente por hipoinsuflación. Nódulo pulmonar sólido de 13 mm en el segmento basal lateral del lóbulo inferior izquierdo. No se observa derrame pleural. Nódulos sólidos diafragmáticos posteriores izquierdos, el mayor de 39 mm. Grandes vasos mediastínicos de calibre conservado, con placas de ateroma parietales parcialmente calcificadas aórticas y en troncos supraaórticos. Aumento de tamaño de la aurícula izquierda. Linfonodos mediastínicos de tamaño normal. Dispositivo marcapaso en pared torácica anterior izquierda con electrodo con extremo en ventrículo derecho.

IMPRESIÓN:
Nódulo pulmonar izquierdo de naturaleza indeterminada. Nódulos sólidos diafragmáticos izquierdos, pudieran correspondera a implantes secundarios. Ateromatosis cálcica aórtica y de troncos supraaórticos. Dilatación de aurícula izquierda.